Informe de TC de tórax
Hallazgos: Árbol traqueo-bronquial principal permeable. Pulmones adecuadamente insuflados, no se observan imágenes de condensación. No se identifican imágenes en vidrio esmerilado ni bronquiolectasias descritas en examen anterior. Ha aparecido un nódulo de 4 mm en el LSI (imagen 44). Superficie pleural y pericárdica sin alteraciones. Silueta cardíaca de tamaño normal. Grandes vasos mediastínicos son de trayecto y calibre conservado. Aorta ascendente mide 36 mm y la descendente 28 mm y el tronco de la pulmonar 26 mm. Presenta algunas calcificaciones parietales calcificadas aórticas. Linfonodo paraaórtico de 10 mm, sin cambios respecto a examen previo. Tiroides aumentada de tamaño. Lesión de estirpe lipomatosa infraespinosa derecha.
Impresión diagnóstica: Aparición de un pequeño nódulo pulmonar izquierdo.